INFORME DE TC DE TÓRAX

HALLAZGOS:
Tráquea y bronquios principales permeables. Engrosamiento difuso de las paredes bronquiales. Parénquima pulmonar de volumen y arquitectura conservados. Atelectasia subsegmentaria en lóbulo medio y la língula. Nódulo en vidrio esmerilado puro de 5 mm en lóbulo superior derecho (imagen 65). Corazón y grandes vasos de leve trayecto conservados, calcificación leve de las arterias coronarias. La arteria pulmonar presenta diámetro de 34 mm y la aorta ascendente 35 mm. No observo alteración de la pleura, ni el pericardio. La imagen de abdomen superior muestran disminución de la densidad del hígado, y un nódulo de 15 mm en la glándula suprarrenal derecha, con una densidad de 16 UH.

IMPRESIÓN:
Alteración difusa de la vía aérea caracterizada por engrosamiento de las paredes bronquiales. Nódulo pulmonar de naturaleza indeterminada. Leve calcificación aortocoronaria. Esteatosis hepática. Nódulo suprarrenal indeterminado, a caracterizar con TC o RM dedicadas.